TC de tórax
Descripción de hallazgos: Tráquea y bronquios principales permeables. Pulmones poco insuflados, con extensas bandas atelectásicas en ambos lóbulos inferiores mayor a derecha. Derrame pleural bilateral de leve cuantía, a izquierda, con realce lineal de las hojas pleurales y a derecha con las características de una colección, con burbujas de gas en posición no dependiente y realce de ambas hojas pleurales, se continúa con un trayecto hiperdenso en la pared torácica y lateral derecho. En la aorta torácica, persiste el hematoma periaórtico que actualmente presenta un área en semiluna hipodensa, periaórtica, lo que sugiere ausencia de sangrado reciente. No se observa filtración de medio de contraste a través de la endoprótesis. Troncos supraaórticos permeables. Aorta ascendente de calibre y trayecto normal. Corazón de tamaño normal, leve derrame pericárdico.
Impresión: Colección hidroaérea organizada del plano pleural derecho, con los caracteres de un empiema. Atelectasia lobar inferior derecha. Leve derrame pleural izquierdo. Endoprótesis de la aorta descendente, sin evidencia de filtración. Mínimo derrame pericárdico.